Tomografía computada de tórax
Descripción de hallazgos: Fractura conminuta de la clavícula derecha. Fractura de los arcos costales de la primera a la undécima costilla derechas, asociadas a aumento de volumen y enfisema de las partes blandas de la pared torácica anterolateral derecha. No se observan otra lesiones óseas traumáticas ni destructivas. Tráquea y bronquios principales permeables. Parénquima pulmonar derecho con algunas áreas focales de opacidades en vidrio esmerilado en los 3 lóbulos que, dado el contexto traumático, pueden corresponder a focos de contusión pulmonar. Atelectasias segmentarias basales posteriores del lóbulo inferior derecho y subsegmentarias en el lóbulo inferior izquierdo. Quiste pulmonar derecho. Neumotórax derecho de leve a moderada cuantía. No se observa derrame pleural ni pericárdico. Corazón de tamaño normal. Grandes vasos mediastínicos de calibre normal. Linfonodos mediastínicos menores de 10 mm. Aumento de volumen del pectoral mayor derecho.
Impresión: Fractura clavicular derecha y fractura de los arcos costales 1º al 11º derechos, asociadas a algunos focos parenquimatosos derechos compatibles con contusión pulmonar. Neumotórax derecho de leve a moderada cuantía.